Hallazgos:
Árbol traqueo-bronquial principal permeable. No se observa focos de condensación ni nódulos pulmonares de carácter sospechoso. Bandas atelectásicas en ambas bases. Leve derrame pleural derecho. Neumotórax derecho moderado asociado a atelectasias segmentarias hacia los lóbulos superior derecho y medio. No se observa neumomediastino ni derrame pericárdico. Corazón de tamaño normal. Grandes vasos mediastínicos de calibre y trayecto normales. Enfisema de partes blandas de la pared torácica posterolateral derecha y en el retroperitoneo derecho. No se identifica linfonodos mediastínicos aumentados de tamaño. Esqueleto torácico sin lesiones traumáticas ni destructivas evidentes.

Impresión:
Neumotórax derecho moderado, asociado a enfisema partes blandas de la pared torácica y del retroperitoneo derecho. Leve derrame pleural derecho.